Informe de TC de tórax

Hallazgos:
Árbol traqueo-bronquial principal permeable. Algunas bronquiectasias en el segmento basal posterior del lóbulo inferior izquierdo. Pulmones sin imágenes de condensación. Nódulos sólidos de 4 mm en el segmento basal lateral y superior del lóbulo inferior derecho (imágenes 181 y 124). No se observa derrame pleural ni neumotórax. Pequeños focos de engrosamiento pleural apical bilateral. Corazón de tamaño normal. Vasos mediastínicos de trayecto y calibre normales. Calcificaciones parietales en aorta y coronarias. No se observa adenopatías mediastínicas. Linfonodos calcificados mediastínicos, hiliares y cervical inferior derecho. Esqueleto torácico sin lesiones traumáticas ni infiltrativas evidentes. Pequeña hernia diafragmática posterior derecha con contenido adiposo. Nódulo hepático calcificado en el segmento VII. Quiste renal derecho de 42 mm. Vesícula biliar parcialmente distendida, con cálculos en su interior.

Impresión:
Pequeños nódulos pulmonares en el lóbulo inferior derecho, de naturaleza indeterminada. Bronquiectasias en lóbulo inferior izquierdo. Ateromatosis aortocoronaria. Colecistolitiasis.